TC de tórax
Hallazgos: Tráquea y bronquios principales permeables. Múltiples nódulos pulmonares bilaterales de distribución aleatoria, de distintos tamaños, que han aumentado en tamaño y especialmente en número. A modo de ejemplo, el nódulo del segmento medial del LM actualmente mide 11 mm y previamente media 8 mm. Algunos de los nódulos, tanto nuevos como previamente visibles actualmente demuestran cavitación. No se observa focos de condensación. Superficie pleural y pericárdica sin alteraciones evidentes. Adenopatías paraesofágicas de hasta 14 mm, sin cambios significativos. Cambios degenerativos de columna dorsal. No se identifican lesiones óseas infiltrativas. Reservorio quimioterapia en región pectoral derecha, con extremo distal de catéter en aurícula derecha.
Impresión: Significativo aumento del tamaño y número de los nódulos pulmonares bilaterales metastásicos. Adenopatías mediastínicas.